TC DE TÓRAX
DESCRIPCIÓN DE HALLAZGOS: Se logra adecuado contraste a nivel de arteria pulmonar y ramas segmentarias. No se observan defectos de llenado sugerentes de trombos. Arteria pulmonar a nivel de la bifurcación mide 23 mm, calibre normal. Cámaras cardiacas de tamaño normal, sin desviación de septo y con relación VD/VI menor a 1. reflujo de contraste a venas hepaticas. Árbol tráqueo-bronquial principal permeable. Grandes vasos mediastínicos de trayecto y calibre normales. Calcificaciones parietales calcificadas en aorta. Cerclaje metálico continuo medioesternal. Clips de cirugía de revascularizacion miocárdica. Pulmones bien insuflados, sin imágenes de condensación . Bandas atelectásicas subsegmentarias en lóbulo medio e inferior izquierdo. Múltiples nódulos menores a 5 mm, de distribución mayoritariamente subpleural y de naturaleza indeterminada. No se observa derrame pleural. No se observa linfonodos mediastínicos aumentados de tamaño. Cambios degenerativos de columna dorsal.
IMPRESIÓN: Examen negativo para tromboembolismo pulmonar. Reflujo valvular tricuspideo. Espondilosis dorsal.